Hallazgos: Tráquea y bronquios principales permeables. No se observa focos de condensación. Nódulo pulmonar subsólido de 6 mm en segmento anterior del lóbulo superior izquierdo (imagen 86). Nódulo calcificado de 4 mm en segmento apical del lóbulo superior derecho (imagen de 52). Nódulos en vidrio esmerilado de 10 y 4 mm en el segmento basal posterior del lóbulo inferior izquierdo (imágenes 205 y 227). Superficie pleural y pericardica sin alteraciones. Grandes vasos mediastinicos de calibre normal. Como variante anatómica se observa emergencia de la arteria vertebral izquierda del arco aórtico. Calcificaciones parietales aórticas. En arteria subsegmentaria del segmento posterior del lóbulo inferior izquierdo observan defectos de llene con aspecto de un trombo. Corazón de tamaño normal. No se observa linfonodos mediastínicos aumentados de tamaño. Cambios degenerativos en columna dorsal. No se observa lesiones infiltrativas evidentes. Pequeña hernia diafragmática anterior con contenido adiposo Nódulo tiroideo, en mejor definido y de mayor tamaño en el lado izquierdo de 18 mm.
Impresión: Signos de tromboembolismo pulmonar subsegmentario basal izquierdo. Pequeña opacidad nodulares en vidrio esmerilado, inespecífica. Nódulo tiroideo izquierdo. Ateromatosis aórtica.